Informe de TC de tórax
Hallazgos: Tráquea y bronquios principales permeables. No se observan imágenes de condensación. No se observa derrame pleural. Grandes vasos mediastínicos de calibre y trayecto conservados. No se observan linfonodos mediastínicos ni hiliares aumentados de tamaño. Corazón de tamaño normal. Pericardio sin alteraciones. Catéter reservorio en pared torácica anterior izquierda con extremo en vena cava superior.
Impresión: Examen sin hallazgos patológicos.